Hallazgos:
Vía aérea principal permeable. No se observa focos de condensación ni nódulos sospechosos. Mínimo enfisema pulmonar centrolobulillar. Grandes vasos mediastínicos permeables y de calibre conservado. Reservorio de quimioterapia en región pectoral derecha, con extremo distal de catéter en vena cava superior. Corazón de tamaño normal, no se observa derrame pericárdico. Linfonodos mediastínicos de tamaño normal. Pequeñas adenopatías hiliares derechas de 8 mm. Aumento difuso de tamaño de la glándula tiroides. Esqueleto torácico sin lesiones destructivas.

Impresión:
Pequeñas adenopatías hiliares derechas, inespecíficas. Bocio difuso.